TC de tórax
Hallazgos: Examen técnicamente adecuado, con buena opacificación de la arteria pulmonar y sus ramas. No se observan defectos de llene en el árbol arterial pulmonar compatibles con trombos. Tronco de la arteria pulmonar de 26 mm de diámetro. Cámaras cardiacas de tamaño aumentado, con relación VD/VI < 1. Dilatación aneurismática de la aorta ascendente, de hasta 42 m. Restantes grandes vasos mediastínicos con diámetro respetado. Ateromatosis parietal calcica del arco aortico y del origen de la arteria subclavia izquierda. No se observan linfonodos mediastínicos aumentados de tamaño. Hernia hiatal de contenido adiposo, paraesofagica. Superficies pleurales y pericardio sin alteraciones. Árbol traqueo-bronquial principal permeable. Pulmones parcialmente insuflados, sin imágenes de condensación ni nódulos mayores a 3 mm. Se observa engrosamiento del intersticio peribroncovascular y septal bibasal, de predominio a derecha. Pequeñas bandas atelectasias subsegmentarias bibasales. Quistes pulmonares bibasales, el mayor mide 20 mm y se ubica en el segmento anteromedial del LII. Imágenes sugerentes de lesiones osteoliticas de los cuerpos vertebrales T10- T11 y T12. Foco denso en aspecto posterolateral del 5to arco costal izquierdo.
Impresión: Examen sin evidencias de tromboembolismo pulmonar. Dilatación aneurismática de la aorta ascendente. Ateromatosis parietal calcica del arco aortico y del origen de la arteria subclavia izquierda. Hernia hiatal con contenido adiposo periesofagica. Engrosamiento del intersticio peribroncovascular y septal bibasal, de predominio a derecha, inespecífico, dado su distribución asimétrica considerar dentro de los diagnósticos diferenciales linfangitis carcinomatosa, otra posibilidad es edema pulmonar inicial. Quistes pulmonares bibasales, inespecíficos. Foco denso compatible con enostosis en 5to arco costal izquierdo.Imágenes sugerentes de lesiones osteoliticas de los cuerpos vertebrales T10- T11 y T12. Se sugiere evaluar en forma dirigida.